Hallazgos: Árbol tráqueo-bronquial principal permeable. Pulmones normalmente insuflados, no se observa imágenes de condensación ni nódulos mayores de 4 mm. No se observan las opacidades reticulares periféricas basales descritas en examen anterior. Persiste imagen quística en segmento superior del lóbulo inferior derecho, sin cambios. Pleura y pericardio sin alteraciones. Corazón de tamaño normal. Grandes vasos mediastínicos y supraaórticos de configuración y calibre normal. No se observa derrame pleural ni linfonodos mediastínicos aumentados de tamaño. Lesiones óseas blásticas compatibles con implantes secundarios, más evidentes y de mayor tamaño que en estudio anterior. Reservorio de quimioterapia en región pectoral derecha, con extremo distal del catéter en VCS.
Impresión: Aumento del compromiso óseo metastásico.